Informe de TC de tórax
Hallazgos: Vía aérea principal permeable. No se observan focos de condensación. Opacidades reticulares periféricas bilaterales, de predominio basal, es escasas bronquiolectasias por tracción, sin cambios. No se observan nódulos pulmonares sospechosos. No se observa derrame pleural. Grandes vasos mediastínicos de trayecto y calibre conservados. Corazón de tamaño normal. Mínimo engrosamiento del pericardio, sin variaciones. Linfonodos mediastínicos sin cambios. Pequeña hernia hiatal por deslizamiento e imagen de dudoso engrosamiento parietal del esófago distal, sin cambios.
Impresión: Examen sin variaciones respecto a estudios previos.